TOMOGRAFÍA COMPUTADA DE TÓRAX

DESCRIPCIÓN DE HALLAZGOS:
Examen técnicamente limitado por artefacto de movimiento respiratorio en cortes superiores. Árbol tráqueo-bronquial principal permeable. Nódulos calcificados de 2 y 3 mm en lóbulo medio y LID. No se observa derrame pleural ni neumotórax. No se observa linfonodos mediastínicos aumentados de tamaño. Grandes vasos mediastínicos de trayecto y calibre normal. Extensa ateromatosis calcica aórtica y arterias coronarias. Corazón de tamaño normal. Fracturas no recientes de los arcos posteriores de las 10º, 11º y 12º costilla derechas. Implantes secundarios en los cuerpos vertebrales y costales.

IMPRESIÓN DIAGNÓSTICA:
Fracturas no recientes del arco posterior de las 10º, 11º y 12º costilla derechas. Implantes secundarios vertebrales y costales. Extensa ateromatosis calcica aórtica y arterias coronarias.